Informe de TC de tórax

Hallazgos:
Vía aérea principal permeable. Opacidades de relleno alveolar y en vidrio esmerilado en los lóbulos inferiores, mayor a derecha, asociadas a algunos signos de disminución de volumen. Opacidades en vidrio esmerilado pequeñas peribroncovasculares en lóbulo medio y lóbulo superior derecho. Pequeños nódulos pulmonares bilaterales, los mayores de 5 mm en segmentos basal posterior y basal lateral del lóbulo inferior izquierdo. No se observa derrame pleural. Grandes vasos mediastínicos de calibre conservado, con placas de ateroma calcificadas parietales aórticas. Corazón de tamaño conservado. Calcificaciones en arterias coronarias. Linfonodos mediastínicos de tamaño normal. Ascenso del cuerpo y antro gástricos al tórax a través del hiato diafragmático, así como de tejido adiposo abdominal y parte del páncreas. Pequeña hernia diafragmática posterior derecha con contenido adiposo. Vesícula biliar moderadamente distendida, con algunos cálculos en su lumen.

Impresión:
Opacidades de relleno alveolar y en vidrio esmerilado en lóbulos inferiores, y en menor medida, en lóbulo superior derecho, posiblemente de naturaleza inflamatoria-infecciosa. Pequeños nódulos pulmonares bilaterales de naturaleza indeterminada. Gran hernia hiatal, con estómago, páncreas y tejido adiposo abdominal ascendidos al tórax. Ateromatosis cálcica aórtica y de arterias coronarias.